Informe de TC de tórax

Hallazgos:
Vía aérea principal permeable. Atelectasias en banda bibasales y banda pleuroparenquimatosa anterior en el lóbulo superior izquierdo, esta última sin cambios. Engrosamiento septal liso bilateral, sin cambios, que puede reflejar edema intersticial. No se observan focos de condensación. Derrame pleural laminar bilateral. Corazón aumentado de tamaño con dilatación biauricular, sin cambios. Moderado derrame pericárdico. Aorta permeable con dilatación de su porción ascendente de hasta 40 mm, sin cambios. Ateromatosis aórtica y de vasos supraaórticos. Tronco de la arteria pulmonar permeable y de calibre normal, mide 26 dm. Venas yugulares internas permeables. Cambios post esofagogastrectomía con esofagostomía infraclavicular izquierda sin colecciones adyacentes, sin cambios. Se acompaña de ascenso retroesternal enteral, con esófago-entero anastomosis cervical, sin colecciones circundantes. Mínimo neumomediastino anterior y superior, residual postquirúrgico. No se identifican linfonodos mayores de 10 mm ni lesiones óseas de aspecto agresivo. Catéter venoso central de inserción periférica a derecha, con extremo distal en aurícula ipsilateral. Pequeño nódulo de 7 mm en el tejido celular subcutáneo profundo del aspecto anterior izquierdo de la pared torácica, inespecífico.

Impresión diagnóstica:
Esofagostomía y cambios post esófago-entero anastomosis cervical con ascenso de asas retroesternal, sin colecciones circundantes. Derrame pleural laminar bilateral. Moderado derrame pericárdico. Resto del estudio sin cambios.